Hallazgos:
Examen técnicamente adecuado, con buena opacificación de la arteria pulmonar y sus ramas. Defectos de lleno hipodenso de ramas segmentarias para los lóbulos medio e inferior derechos y defecto parcial en arteria pulmonar izquierda y algunas ramas para segmento basales izquierdos. Tronco de la arteria pulmonar de 28 mm de diámetro. Cámaras cardiacas de tamaño conservado, con relación VD/VI < 1. Grandes vasos mediastínicos sin alteraciones, con algunas placas de ateroma calcificado en el arco aórtico. Linfonodos periaórticos aumentados de tamaño hasta 11 mm el eje venoso. Superficies pleurales y pericardio sin alteraciones. Árbol traqueo-bronquial principal permeable. Enfisema paraseptal y centrolobulillar. Condensación atelectásica basal subsegmentaria posterior izquierda. Esqueleto torácico sin lesiones.

Impresión:
Tromboembolismo pulmonar agudo multisegmentario bilateral, sin signos de sobrecarga ventricular derecha. Condensación atelectásica basal subsegmentaria posterior izquierda. Enfisema pulmonar. Ateromatosis de la aorta.